TC de tórax

Antecedentes clínicos:
Hipertensión pulmonar severa en estudio.

Descripción de hallazgos:
Adecuado contraste de la arteria pulmonar y sus ramas. No se observa defectos de llene sugerentes de trombos de tipo agudo ni crónico. El tronco de la arteria pulmonar es de calibre normal, mide 20 mm, sin embargo, sus ramas principales se encuentran muy dilatadas y hay amputación brusca de las ramas segmentarias. Corazón aumentado de tamaño por dilatación de las cámaras derechas. El grosor parietal del VD es normal. Dilatación de la porción distal del seno coronario. Leve derrame pericárdico. Calcificaciones en arterias coronarias. Aorta torácica de calibre normal, con calcificaciones parietales. Arterias bronquiales superiores prominentes. Leve derrame pleural izquierdo y laminar derecho. No se observa adenopatías. Vía aérea principal permeable. No se observa focos de condensación ni nódulos de carácter sospechoso. Atelectasia parcial del lóbulo inferior izquierdo. Patrón de atenuación en mosaico pulmonar bilateral, con escasas estructuras vasculares en las áreas hipodensas. Esqueleto torácico sin lesiones de tipo infiltrativo. Incurvación escoliótica de columna dorsal media de convexidad derecha.

Impresión:
Sin evidencias de tromboembolismo pulmonar. Signos de hipertensión pulmonar. Ateromatosis aortocoronaria. Leve derrame pleural izquierdo y laminar derecho.